Descripción de hallazgos: Árbol traqueo-bronquial principal permeable. No se identifica focos de condensación ni nódulos de carácter sospechoso. Opacidades subpleurales bibasales en zonas de declive, de aspecto hipoventilatorio. Superficies pleurales y pericardio sin alteraciones. Corazón de tamaño normal. Calcificaciones en arterias coronarias y en el plano valvular aórtico. Grandes vasos mediastínicos de trayecto y calibre normales. Tronco de la arteria pulmonar de 29 mm de diámetro. No se observa linfonodos mediastínicos aumentados de tamaño. Esqueleto torácico sin lesiones destructivas.
Impresión: Ateromatosis coronaria.